INFORME DE TC DE TÓRAX

DESCRIPCIÓN DE HALLAZGOS:
Árbol traqueobronquial principal permeable. Resolución prácticamente completa del foco de condensación en relación a la bifurcación de los bronquios para el lóbulo superior derecho así como de las opacidades de aspecto atelectásicas del lóbulo medio, persistiendo algunas en vidrio esmerilado peribronquiales y leve engrosamiento de los septos. También han disminuido levemente de tamaño algunas de las múltiples adenopatías mediastínicas, en particular las paratraqueales derechas y prevasculares, con la de mayor tamaño paratraqueal inferior derecha de 16 mm en su eje menor (antes 22 mm). Persisten las adenopatías supraclaviculares así como las paraaórticas y algunas retrocrurales de menor tamaño. Persiste el moderado derrame pleural izquierdo que no ha variado significativamente. No se aprecian signos de loculación ni engrosamientos pleurales nodulares evidentes en este estudio. El leve derrame pleural izquierdo ha disminuido, siendo actualmente mínimo. Tronco en arteria pulmonar de 30 mm. Aorta torácica de calibre normal, con algunas placas parietales calcificadas, así como en el origen de la arteria subclavia izquierda. Corazón de tamaño normal. Stent en DA y calcificaciones en vasos coronarios Evaluación parenquimatosa limitada por artefactos de movimiento aunque se observan posibles micronódulos en relación a la cisura izquierda. Atelectasias subsegmentarias bilaterales, mayores en el lóbulo superior derecho, lóbulo medio y língula. Esqueleto torácico sin lesiones agresivas. Signos de daño hepático crónico.

IMPRESIÓN DIAGNÓSTICA:
Resolución significativa del foco de condensación en lóbulo superior derecho y del compromiso atelectásico del lóbulo medio Múltiples adenopatías mediastínicas bilaterales, supraclaviculares, retrocrurales y paraaórticas, con algunas de las mediastínicas de menor tamaño ¿origen linfoproliferativo? Aparente patrón micronodular en relación a la cisura izquierda, lo que asociado a las adenopatías en mediastíno sugieren considerar también dentro de las posibilidades sarcoidosis. Derrame pleural moderado a derecha que no ha variado significativamente. Mínimo derrame izquierdo. Dilatación del tronco de la arteria pulmonar. Ateromatosis aórtica y coronaria. Cirrosis hepática.